Hallazgos:
Árbol traqueo-bronquial principal permeable. En el tercio superior de la traquea, en su aspecto posterolateral derecho se observa un divertículo con contenido mucoso y burbujas en su interior y que mide 18 mm, sin cambios significativos respecto al estudio previo. Pulmones adecuadamente insuflados, sin imágenes de condensación. Persiste pequeño nódulo calcificado en el segmento apical del LSD, sin cambios. No se observan otros nódulos mayores a 3 mm. Atelectasia subsegmentaria en el segmento lateral del lóbulo medio con calcificaciones de aspecto residual, sin cambios. Superficies pleurales sin variaciones. Cambios postquirúrgicos de esternotomia media, con suturas metálicas las cuales impresionan continuas. Se aprecia otra estructura de densidad metálica en el aspecto anterior del arco aortico, que puede corresponder a una sutura metálica. Válvula aortica protésica. Electrodos epipericardicos. Corazón levemente aumentado de tamaño. Grandes vasos mediastínicos de trayecto normales. La aorta ascendente mide hasta 39 mm de diámetro mayor. No se observan linfonodos mediastínicos aumentados de tamaño. Linfonodos calcificados subcarinales, en el hilio pulmonar derecho y en relación al bronquio para el lóbulo medio, de hasta 13 mm. Esqueleto torácico sin lesiones.

Impresión:
Sin hallazgos sugerentes de diseminación secundaria en el tórax. Diverticulo traqueal, sin cambios. Cambios postquirrugicos de reemplazo valvular aortico.